Informe de TC de tórax

Descripción de hallazgos:
Árbol traqueo bronquial principal permeable. Parénquima pulmonar sin imágenes de condensación ni nódulos mayores de 4 mm. Pequeña banda atelectásica subsegmentaria posterior del lóbulo superior derecho. Corazón de tamaño normal. No se observa derrame pericárdico. Grandes vasos mediastínicos son de trayecto y calibre normales, permeables. No se observan linfonodos mediastínicos aumentados de tamaño. Persiste el aumento de tamaño del timo sin cambios significativos. Esqueleto torácico sin evidentes lesiones óseas destructivas.

Impresión:
Examen sin evidencias de diseminación intratorácica del primario conocido.